Tomografía computada de tórax

Hallazgos:
Árbol tráqueo-bronquial principal permeable. Retracción de estructuras broncovasculares en el lóbulo superior derecho y segmento superior del LID de predominio central compatible con secuelas de radioterapia. Grandes vasos mediastínicos de trayecto y calibre normal. Se mantienen de igual morfología y tamaño con nódulos de 5 mm o menos en ambos pulmones, el mayor en el lóbulo inferior izquierdo. No se observa derrame pleural. No se observa linfonodos mediastínicos aumentados de tamaño. Corazón de tamaño normal. Imagen aérea quística en el lóbulo superior izquierdo periférica sin variación. Hernia hiatal.

Impresión:
Control de nódulos pulmonares bilaterales sin variación significativa con respecto a estudio previo. Secuelas de neumonitis actínica en pulmon derecho.